Tomografía computada de tórax

Hallazgos:
Aorta de calibre normal. No se observa imagen de coartación aórtica. No se observa imagen de disección ni hematoma intramural. Cámara cardiaca de tamaño normal. Válvula aórtica tricúspide. Insuflación pulmonar adecuada. No se observa focos de condensación. El árbol traqueo bronquial principal se observa permeable.